Hallazgos: Árbol traqueo-bronquial principal permeable. No se observa focos de condensación. No han aparecido nódulos sospechosos. Superficies pleurales sin alteraciones. Corazón de tamaño normal. Pericardio sin alteraciones. Grandes vasos mediastínicos de trayecto y calibre conservados. Mínima ateromatosis aórtica. Adenopatías axilares sin cambios significativos. Adenopatía epipericárdica derecha ha aumentado de tamaño, actualmente mide 8 mm (en examen previo 6 mm). En la mama derecha ha aparecido nódulo de 10 mm en cuadrantes internos. No se observan lesiones óseas destructivas en el esqueleto torácico. Hernia hiatal por deslizamiento. Reservorio quimioterapia pectoral derecho con extremo distal de catéter en vena cava superior.
Impresión: Adenopatía paracardíaca derecha, de mayor tamaño. Nódulo mamario derecho de reciente aparición, se sugiere complementar estudio.